Tomografía computada de tórax

Hallazgos:
Vía aérea central permeable. Bronquiectasias cilíndricas del lóbulo medio, la língula y ambos lóbulos inferiores, asociada a impactación mucosa en la vía aérea distal. No observo áreas de condensación, nódulos sospechosos ni masas pulmonares. Superficies pleurales, pericardio sin alteraciones. Adenopatías paratraqueales y subcarinales, posiblemente reactivas. Corazón y grandes vasos mediastino de calibre y trayecto normal. No observo lesiones óseas destructivas.

Impresión diagnóstica:
Sin evidencias de diseminación torácica. Extensa alteración de la vía aérea caracterizada por bronquiectasias y bronquiolitis exudativa, sospechoso de infección por micobacterio atípico.